Hallazgos: Tráquea y bronquios permeables. Secreciones en la tráquea. Engrosamiento bronquial bilateral. Enfisema centrolobulillar y paraseptal mayor en los lóbulos superiores. En el segmento apical del lóbulo superior derecho se observa un nódulo lobulado y espiculado de 14 mm de diámetro. Leve derrame pleural derecho. Condensación subpleural basal posterior bilateral de aspecto atelectásico. Corazón de tamaño normal. La aorta ascendente mide 32, la descendente 27 mm. La arteria pulmonar principal mide 29 mm. Calcificaciones y placas de ateroma parietales aórticas y de arterias coronarias. Arteria subclavia derecha retroesofágica. Moderado derrame pericárdico con densidad de 12 UH. Glándulas suprarrenales normales. Vía venosa yugular derecha con extremo en vena cava superior. En el lóbulo tiroideo derecho se observa un nódulo de 16 mm.
Impresión diagnóstica: Enfisema pulmonar. Nódulo pulmonar en el LSD de 14 mm sospechoso de una lesión neoplásica. Moderado derrame pericárdico. Ateromatosis aórtica y de arterias coronarias. Nódulo tiroideo derecho.